TOMOGRAFÍA COMPUTADA DE TÓRAX
DESCRIPCIÓN DE HALLAZGOS: Tráquea y bronquios principales permeables y de calibre normal. Enfisema centrolobulillar y paraseptal moderado. Cambios cicatriciales en ambos lóbulos superiores. En el segmento posterior del lóbulo inferior derecho se visualiza un nódulo sólido, ovalado y bien delimitado, de 2.7 cm de diámetro, que presenta algunas áreas de baja densidad, en rango adiposo. Luego de la inyección de contraste endovenoso se observa leve captación de esta lesión que varía entre 15 y 17 UH. No se observan otros nódulos pulmonares ni reacción pleural. Grandes vasos de configuración y calibre conservado. Ateromatosis aórtica. Corazón de tamaño normal. No se observan linfonodos hiliares o mediastínicos aumentados de tamaño. Glándulas suprarrenales normales.
IMPRESIÓN DIAGNÓSTICA: Nódulo pulmonar en el lóbulo inferior derecho, con densidades en rangos adiposos en su espesor y captación no significativa de medio de contraste, sugerente de corresponder a un hamartoma. Moderado enfisema pulmonar. Cambios cicatriciales en el lóbulo superior derecho. Ateromatosis aórtica.